INFORME DE TC DE TÓRAX
HALLAZGOS: El examen muestra un hematoma intramural de la aorta ascendente que se extiende desde su raíz hasta la porción distal del arco aórtico, posterior al origen de la arteria subclavia izquierda, caracterizado por hiperdensidad parietal espontánea circunfenrencial y en forma de semiluna, que desplaza las placas de ateroma calcificadas hacia el lumen. Extensa enfermedad ateromatosa de toda la aorta torácica y arterias subclavias. Algunas de las placas ateromatosas de la aorta descendente y abdominal impresionan ulceradas. Tronco de la arteria pulmonar de 26 mm de diámetro. Corazón de tamaño normal. Se identifica una prótesis valvular aórtica y moderada ateromatosis coronaria. Linfonodos mediastínicos de tamaño normal. Superficies pleurales y pericardio sin alteraciones. Árbol traqueo-bronquial principal permeable. Áreas de vidrio esmerilado en el segmento anterior del LSI y basal lateral del LII, esta última asociada a pequeña lesión quística, inespecíficas. Suturas de esternotomía bien posicionadas,
IMPRESIÓN DIAGNÓSTICA: Hematoma intramural Stanford A según lo descrito. Externa enfermedad ateromatosa de la aorta torácica y abdominal y de las arterias subclavias en su tercio proximal y coronarias. Pequeñas áreas en vidrio esmerilado a izquierda según lo descrito, inespecíficas.